Informe de TC de tórax
Hallazgos: Examen técnicamente adecuado, con buena opacificación de la arteria pulmonar y sus ramas. No se observa defectos de llene en el árbol arterial pulmonar que sugieran trombos agudos ni crónicos. Tronco de la arteria pulmonar de calibre normal, mide 24 mm de diámetro. Cámaras cardiacas de tamaño normal, con relación ventricular VD/VI < 1. Grandes vasos mediastínicos sin alteraciones. Algunas placas de ateroma parcialmente calcificadas en el arco aórtico, aorta descendente y origen de la subclavia izquierda. No se observa linfonodos mediastínicos aumentados de tamaño. Superficies pleurales y pericárdica sin alteraciones. Árbol traqueo-bronquial principal permeable. Pulmones sin imágenes de condensación. Nódulos pulmonares sólidos de 5 mm en el segmento apicoposterior del LSI (imagen 92, serie 2) y en el segmento posterior del lóbulo superior derecho (imagen 113). Algunos pequeños nódulos pulmonares calcificados, benignos. Imagen quística pulmonar aislada de 13 mm en el lóbulo inferior izquierdo, inespecífica. Esqueleto torácico sin lesiones traumáticas ni infiltrativas evidentes. Pequeña hernia hiatal.
Impresión: Examen sin signos de tromboembolismo pulmonar ni hallazgos imagenológicos de hipertensión pulmonar. Pequeños nódulos pulmonares bilaterales, indeterminados. Ateromatosis aórtica. Pequeña hernia hiatal.